Descripción de hallazgos:
Se logra adecuado contraste a nivel de arteria pulmonar y ramas segmentarias. No se observan defectos de llene sugerentes de trombos. Arteria pulmonar a nivel de la bifurcación de calibre normal. Cámaras cardiacas de tamaño normal, sin desviación de septo y con relación VD/VI menor a 1. Válvulas protésicas tricuspídea y aórtica. Árbol tráqueo-bronquial principal permeable. Grandes vasos mediastínicos de trayecto y calibre normal. Ateromatosis cálcica aórtica. Pulmones bien insuflados, sin imágenes de condensación. Tres nódulos sólidos de 4, 2 y 2 mm en el segmento apical del LSD, de menor tamaño que en examen previo. No se observa derrame pleural. Pequeña banda atelectásica basal derecha. Linfonodo mediastínicos sin cambios con respecto a examen previo. Ascenso de hemidiafragma izquierdo. Electrodo de marcapasos ubicado en ventrículo derecho. Alambres de cerclaje esternal sin alteraciones.

Impresión:
Examen negativo para tromboembolismo pulmonar. Nódulos sólidos pulmonares derechos estables. Ateromatosis cálcica aórtica. Ascenso de hemidiafragma izquierdo.